Hallazgos: Tráquea y bronquios principales permeables. Estructuras vasculares mediastínicas de trayecto y calibre normales. No se observa linfonodos mediastínicos aumentados de tamaño. No se observan nódulos pulmonares. Imagen aislada de enfisema en el segmento superior del LII. Corazón de tamaño normal.
Impresión diagnóstica: Sin evidencia de diseminación intratorácica de su enfermedad de base.